Descripción de hallazgos:
Tráquea y bronquios principales permeables. Parénquima pulmonar de volumen y arquitectura normales, sin evidencias de enfermedad pulmonar intersticial. No se demostró nódulos pulmonares sospechosos, ni masas. Corazón y grandes vasos mediastínicos de calibre y trayecto normal, no hay adenopatías mediastínicas. Reservorio en pared torácica superior derecha extremo de catéter en vena cava superior. No se demostró lesiones óseas de tipo destructivas. Nódulo de 3 mm en el lóbulo inferior izquierdo (imagen 238), con características de posible linfonodo, en el estudio previo esta zona presentaba un foco de condensación por lo que no es comparable. Nódulo de 3 mm en lóbulo superior izquierdo (imagen 49) con características de linfonodo típico, sin cambios.

Impresión:
Sin evidencia de diseminación torácica. Pequeños nódulos pulmonares con las características descritas.